Tomografía computada de tórax

Hallazgos:
Árbol tráqueo-bronquial principal permeable. Pulmones bien insuflados, sin imágenes de condensación ni nódulos. Se observa patrón reticular intralobulillar y opacidad en vidrio esmerilado en ambas bases pulmonares, asociado a algunas bronquiolectasias por tracción. Sin evidencia de panalizacion. Además se observa leve enfisema paraseptal, principalmente en lóbulos superiores. No se observa derrame pleural. Grandes vasos mediastínicos de trayecto y calibre normal. Corazón de tamaño normal. No se observa linfonodos mediastínicos aumentados de tamaño. Reservorio de quimioterapia en hemitotax izquierdo y extremo distal de su catéter en vena cava superior.

Impresión:
No se observan hallazgos sugerentes de diseminación secundaria en el tórax. Enfermedad pulmonar intersticial, sin patrón específico de UIP. Leve enfisema paraseptal.